TC de tórax

Hallazgos:
Árbol traqueo-bronquial principal permeable. No se observan focos de condensación. Nódulo sólido en el segmento basal anterior del lóbulo inferior derecho (imagen 236), sin cambios. Engrosamiento septal liso pulmonar bilateral, con algunas tenues opacidades en vidrio esmerilado perihiliares y engrosamiento del intersticio axial. Derrame pleural bilateral moderado, mayor a derecha, que ha aumentado respecto al control, sin signos de complicación. Corazón sin cambios. No se ha agregado derrame pericárdico. Tronco de la arteria pulmonar de 31 mm de diámetro. Arteria subclavia derecha aberrante, de trayecto retroesofágico. No se observan linfonodos mayores de 10 mm. Esqueleto torácico sin lesiones de aspecto agresivo. Secuelas de fracturas del quinto y sexto arco costales anteriores izquierdos. Sobredistensión líquida adyacente a la articulación glenohumeral derecha.

Impresión:
Moderado derrame pleural bilateral que ha aumentado respecto al control previo. Signos de edema pulmonar. Resto sin cambios respecto al estudio previo.